Informe de TC de tórax
Hallazgos: Árbol traqueobronquial principal permeable, de calibre normal, con discreto engrosamiento parietal difuso. No se observa focos de condensación ni nódulos pulmonares sospechosos. Leve engrosamiento septal liso pulmonar bilateral. Derrame pleural laminar izquierdo. Grandes vasos mediastínicos permeables y de calibre normal. Extensas placas de ateroma parietales aórticas y en el origen de los troncos supraaórticos. Disminución de calibre de la vena yugular interna derecha, con algunas colaterales venosas cervicales inferiores y mediastínicas, posiblemente por secuelas de trombosis. Corazón con dilatación del VI, mínima cantidad de líquido pericárdico. Calcificaciones en el anillo mitral y velos de la válvula aórtica, así como extensas en arterias coronarias. Adenopatía hiliar derecha de 16 mm en el eje menor. Alteración difusa de la densidad ósea, posiblemente en contexto de nefropatía crónica.
Impresión diagnóstica: Leves signos de edema pulmonar. Derrame pleural laminar izquierdo. Extensa ateromatosis aortocoronaria. Adenopatía hiliar derecha. Dilatación ventricular izquierda.